Descripción de hallazgos: Árbol tráqueo-bronquial principal permeable. Persisten los múltiples nódulos pulmonares (más de 20), las cuales impresionan haber disminuido de tamaño, el de mayor tamaño se encuentra en el lóbulo inferior derecho, mide 6 mm (previamente 9 mm), excepto un nódulo del segmento anterior del lóbulo superior derecho (imagen 121), que aumentó de 2,4 mm. No se observa imágenes de condensación. Superficie pleural sin alteraciones. Corazón de tamaño normal. Pericardio sin alteraciones. Calcificaciones en arterias coronarias. Grandes vasos mediastínicos de trayecto y calibre normal. Placas de ateroma calcificadas en arco aórtico y vasos supraaórticos. No se observa linfonodos mediastínicos aumentados de tamaño. Pequeños linfonodos hiliares levemente aumentado de tamaño hasta 7 mm. Esqueleto torácico sin evidencias de lesiones infiltrativas. Espondilosis de columna dorsal multisegmentaria y calcificación de ligamento longitudinal anterior. Reservorio de quimioterapia en región pectoral derecha, con extremo distal del catéter en aurícula derecha.
Impresión: Control de cáncer de colon, con nódulos pulmonares bilaterales metastásicos, la mayoría de leve menor tamaño. Pequeñas adenopatías hiliares. Ateromatosis aortocoronaria.